INFORME DE TC DE TÓRAX

HALLAZGOS:
Aorta torácica permeable. Placas de ateromatosis parcialmente calcificadas de la aorta torácica, con irregularidad de la superficie, con una úlcera en el aspecto inferior del arco aórtico que mide 4 mm en profundidad y 9 mm de longitud. No se identifica hematomas periaórticos ni flap de disección. Medidas de la aorta: Anillo valvular: 28 x 22 mm Porción sinusal: 32 x 32 x 33 mm Unión sino-tubular: 29 x 30 mm Aorta ascendente proximal: 33 x 33 mm Aorta ascendente distal: 31 x 30 mm Arco aórtico: 33 x 33 mm Istmo: 31 x 31 mm. Aorta descendente: 27 x 26 mm Tronco de la arteria pulmonar de calibre normal. Corazón de tamaño conservado. Ateromatosis calcificada coronaria. Linfonodos mediastínicos de hasta 10 mm en el grupo paratraqueal inferior derecho, algunos linfonodos calcificados en el hilio derecho. Superficies pleurales y pericardio sin alteraciones. Árbol traqueo-bronquial principal permeable. No se observa imágenes de condensación ni nódulos sospechosos. Calcificaciones endobronquiales en el segmento apical del lóbulo superior derecho. Áreas hiperdensas en las plataformas vertebrales inferiores de T9 a T11, de aspecto no agresivo. Glándula tiroides aumentada de tamaño, con nódulos hipodensos bilaterales.

IMPRESIÓN:
Enfermedad ateromatosa aortocoronaria, con una úlcera del arco aórtico sin signos de complicación actual. Leve dilatación de arco e istmo aórtico. Bocio nodular.